Tomografía computada de tórax
Hallazgos: Árbol traqueo-bronquial principal permeable. Pulmones sin imágenes de condensación. Estabilidad en el tamaño de los nódulos del lóbulo medio y del segmento basal posterior izquierdo, de 4 mm (imágenes 127 y 250, respectivamente). No han aparecido otros nódulos. Banda atelectásica lingular. Superficies pleurales y pericárdica sin alteraciones. Corazón de tamaño normal. Grandes vasos mediastínicos de trayecto calibre conservados. Reservorio de quimioterapia en pared torácica superior izquierda con extremo distal de catéter en vena cava superior. Esqueleto torácico sin lesiones agresivas.
Impresión: Estabilidad en el tamaño de los pequeños nódulos pulmonares. Resto del estudio sin nuevos hallazgos de relevancia que mencionar.